TC de tórax
Hallazgos: Vía aérea central permeable. Tubo traqueal con extremo a 42 mm de la carina. Pequeño traqueocele posterolateral derecho. Extenso derrame pleural bilateral, mayor a izquierda, con densidad de líquido, con contornos algo convexos a derecha. Condensación y atelectasia completa de los lóbulos inferiores. Focos de relleno alveolar y opacidades en vidrio esmerilado en los lóbulos superiores, de predominio central. Engrosamiento septal en los lóbulos superiores. Imagen nodular de 7 mm en el segmento anterior del lóbulo superior derecho. No se observa neumotórax. Grandes vasos mediastínicos de trayecto y calibre conservados. Corazón de tamaño conservado. Calcificaciones coronarias. Catéter central derecho con extremo en vena cava superior. Sonda enteral con extremo en estómago. Algunos linfonodos mediastínicos, menores de 10 mm. Contenido hiperdenso y calcificaciones vesiculares de hasta 4 mm. Calcificación en el seno renal derecho de 2.7 mm.
Impresión: Extenso derrame pleural bilateral, con algunos signos sugerentes de loculación a derecha. Condensación y atelectasia de los lóbulos inferiores. Focos de relleno alveolar bilaterales, compatibles con neumonia multifocal. Colelitiasis. Nefrolitiasis derecha no obstructiva.